Hallazgos: Examen técnicamente adecuado, con buena opacificación de la arteria pulmonar y sus ramas. No se observan defectos de llene en el árbol arterial pulmonar compatibles con trombos. Tronco de la arteria pulmonar de 28 mm de diámetro. Cámaras cardiacas de tamaño conservado, con relación VD/VI menor a 1. Grandes vasos mediastínicos de calibre conservado. Ateromatosis aortica y de vasos supraaórticos calcificada. No se observan linfonodos mediastínicos aumentados de tamaño. Superficies pleurales y pericárdica sin alteraciones. Árbol traqueo-bronquial principal permeable. Pulmones adecuadamente insuflados, sin imágenes de condensación ni nódulos sospechosos. Esqueleto torácico sin lesiones traumáticas ni destructivas evidentes. Porciones visibles del hígado disminuido de tamaño, con aumento de tamaño del caudado y bordes nodulares.
Impresión: Examen sin evidencias de tromboembolismo pulmonar. Ateromatosis aortica y de vasos supraaórticos calcificada. Signos de daño hepático crónico.